INFORME DE TC DE TÓRAX

DESCRIPCIÓN DE HALLAZGOS:
Tráquea y bronquios principales permeables. No se observa imágenes de condensación ni nódulos sospechosos. Nódulos calcificados, benignos. Línea no se observa elementos de enfermedad pulmonar intersticial. Pericardio sin alteraciones. No se observa derrame pleural. Grandes vasos mediastínicos de calibre y trayecto normales. Placas hipodensas en arco y porción descendente de la aorta torácica. Corazón de tamaño normal. Aumento de grosor de las paredes del VI. No se observa adenopatías mediastínicas. Esqueleto torácico sin lesiones de aspecto infiltrativo ni destructiva evidentes. Circulación colateral venosa esplenorrenal. Pequeña lesión hipodensa en segmento hepático VII de 13 mm y otra lesión más pequeña en el segmento IVa, no caracterizables por este estudio.

IMPRESIÓN DIAGNÓSTICA:
Hipertrofia ventricular izquierda. Ateromatosis aórtica.